Informe de TC de tórax
Descripción de hallazgos: Árbol tráqueo bronquial principal permeable. Enfisema centro lobulillar bilateral y quistes enfisematosos. Tenues opacidades reticulares interlobulillares que predominan en lóbulos inferiores hacia posterior. Nódulos pulmonares mal delimitados: de 4 mm en LID (imagen 82) y de 3 mm en este mismo lóbulo (imagen 81). Superficies pleurales sin alteraciones. Pericardio fino. Corazón de tamaño normal. Grandes vasos mediastínicos de calibre conservado. El tronco de la arteria pulmonar mide 32 mm. Calcificaciones parietales aórticas, en tronco supraaórticos y arterias coronarias. Linfonodos mediastínicos calcificados paraaórticos paratraqueales derechos, subcarinales que miden hasta 9 mm. Fracturas antiguas del tercer, cuarto y quinto arco costal anterior derecho y cambios degenerativos en los cuerpos vertebrales dorsales.
Impresión: Nódulos pulmonares de aspecto indeterminado. Ganglios mediastínicos calcificados sugerentes de enfermedad granulomatosa antigua. Ateromatosis aórtica y coronaria. Signos de hipertensión pulmonar. Leve enfisema asociado a alteración intersticial inespecífica bibasal.